Informe de TC de tórax

Hallazgos:
Árbol traqueobronquial principal permeable. No se identifican imágenes de condensación. Dos pequeños nódulos de 5 mm del segmento basal posterior y lateral del lóbulo inferior izquierdo, de bordes bien definidos, con características sugerenes de linfonodos intrapulmonares Atelectasias subsegmentarias del lóbulo inferior derecho y fenómenos hipoventilatorios de ambos lóbulos inferiores. Derrame pleural laminar izquierdo. Corazón de tamaño normal. Pericardio sin alteraciones. Leve ateromatosis coronaria. Grandes vasos mediastínicos de trayecto y calibre conservado. No se identifican linfonodos mediastínicos aumentado de tamaño. En la porción visible del abdomen se identifica lesión ovalada esplénica, de aspecto quístico de 27 mm.

Impresión:
Derrame pleural laminar izquierdo. Ateromatosis coronaria.